Tomografía computada de tórax
Hallazgos: Árbol tráqueo-bronquial principal permeable. Nódulo tiroideo izquierdo, sin cambios. Grandes vasos mediastínicos de trayecto y calibre normal, con unas pequeñas placas calcicas en arco áortico. Pulmones bien insuflados, sin evidencias de condensación ni nódulos. No se observa derrame pleural. Múltiples linfonodos axilares, en ventana aorto pulmonar, paratraqueales y subcarinales menores a 10 mm en su diámetro menor, sin cambios significativos en comparación a examen previo. Corazón de tamaño normal. Pectum excavatum
Impresión diagnóstica: Linfonodos prominentes axilares y mediastínicos, sin cambios significativos en comparación a examen previo. Pectum excavatum